INFORME DE TC DE TÓRAX

DESCRIPCIÓN DE HALLAZGOS:
Aorta torácica de calibre y trayecto normal en todos los segmentos. Vasos supraaórticos de calibre normal. Pequeñas placas ateromatosas calcificadas en arteria subclavia izquierda. Trayecto tortuoso de vasos carotídeos. Arteria vertebral derecha de aspecto hipoplásico. Pericardio sin alteraciones. No se observa derrame pleural. Grandes vasos mediastínicos de calibre y trayecto normales. El tronco de la arteria pulmonar mide 25 mm. No se identifican defectos de llene en la arteria pulmonar ni en sus ramas principales. Placas ateromatosas calcificadas en aorta descendente. Corazón de tamaño normal. Calcificaciones en arterias coronarias. No se identifican adenopatías mediastínicas ni axilares. Árbol traqueo-bronquial principal permeable. No se observan imágenes de condensación ni nódulos pulmonares mayores de 5 mm. Pequeños nódulos pulmonares de morfología poligonal, uno adosado a la cisura mayor (imagen 140) y otro subpleural (imagen 190), que posiblemente corresponden a linfonodos intrapulmonares. Pequeño nódulo de 3 mm en el lóbulo superior izquierdo (imagen 136), inespecífico. Opacidades pleuro parenquimatosas apicales bilaterales, inespecíficas. Imagen cistoídea de 6 mm en lóbulo medio, inespecífica. Atelectasias lineales bibasales. Esqueleto torácico sin lesiones de aspecto infiltrativo evidentes. Dilatación esofágica. Pequeña hernia hiatal por deslizamiento. Nódulos tiroideos bilaterales de hasta 7 mm.

IMPRESIÓN DIAGNÓSTICA:
Ateromatosis aortocoronaria y de vasos supraaórticos. Pequeño nódulo pulmonar en lóbulo superior izquierdo, inespecífico. Hernia hiatal. Nódulos tiroideos bilaterales.